Informe de TC de tórax

Hallazgos:
Se obtiene contraste adecuado de la arteria pulmonar y sus ramas. No se identifican defectos de llene sugerentes de trombo. Aorta de trayecto y calibre normales. No se observa linfonodos mediastínicos aumentados de tamaño. Silueta cardíaca de tamaño normal. Pericardio fino. No se observa foco de condensación pulmonar. Tráquea y bronquios principales permeables. Nódulo sólido de 7 mm de diámetro en lóbulo inferior derecho (imagen 189) . En ambos pulmones se observa además algunos nódulos adosados a la superficie pleural, con aspecto de linfonodos intrapulmonares (imagen 178, 161).

Impresión diagnóstica:
Pequeños nódulos pulmonares de naturaleza indeterminada, algunos con aspecto de linfonodos intrapulmonares.